Tomografía computada de tórax
Hallazgos: Tráquea y bronquios permeables. Enfisema y cambios fibrosos pulmonares sin variaciones. No se observan nódulos pulmonares sospechosos ni focos de condensación. Superficies pleurales normales, sin derrame. Grandes vasos del mediastino y corazón sin cambios. No se observan adenopatías hiliares o mediastínicas. No se identifican lesiones óseas destructivas.
Impresión diagnóstica: Examen sin hallazgos sugerentes diseminación de su enfermedad del tórax y sin cambios al comparar con estudios previos.